INFORME DE TC DE TÓRAX
HALLAZGOS: Árbol traqueo- bronquial principal permeable. Nódulos pulmonares de 4 mm en el segmento lateral del lóbulo medio (imagen 178) y de 3 mm en segmentos basal posterior y basal anteromedial del lóbulo inferior izquierdo (imagen 175 y 184), estables. Superficies pleurales y pericardio sin alteraciones. Grandes vasos mediastínicos de trayecto y calibre normales. No se observa linfonodos mediastínicos aumentados de tamaño. Corazón de tamaño normal. Esqueleto torácico sin lesiones traumáticas ni destructivas. Reservorio quimioterapia en la región pectoral derecha con extremo distal de catéter en aurícula derecha.
IMPRESIÓN: Nódulos pulmonares bilaterales, estables.